TC de tórax
Hallazgos: Dispositivio maracapaso en las partes blandas del hemitorax izquierdo, con electrodo en aurícula derecha. Aorta torácica de calibre y trayecto conservados en todos sus segmentos. Pequeñas placas calcificadas a nivel del arco aortico. Tronco de la arteria pulmonar de 26 mm de diámetro. Corazón aumentado de tamaño. Linfonodos mediastínicos de tamaño normal. Superficies pleurales y pericardio sin alteraciones. Árbol traqueo-bronquial principal permeable, con tubo orortraqueal bien situado a 22 mm de la carina. Parénquima pulmonar parcialmente evaluable por artefacto de movimiento, en estas condiciones se aprecia los pulmones parcialmente insuflados. Se observan multiples areas de atenuación en vidrio esmerilado bilaterales y difusas, asociados a engrosamiento intersticial periférico No se observan áreas de condensación. Leve derrame plerural bilateral, mayor a derecha. Se observa extenso neumomediatino, asociado a enfisema de partes blandas de predominio a derecha, sin evidenciarse una clara solución de continuidad de la vía aérea. Esqueleto torácico sin lesiones.
Impresión: Los hallazgos descritos en el parénquima pulmonar impresionan estar en el contexto de un distres respiratorio. Leve derrame pleural bilateral, mayor a derecha. Extenso neumomediatino asociado a enfisema de partes blandas de predominio a derecha, sin una clara solución de continuidad de la vía aérea.